TC de tórax

Hallazgos:
Examen con artefacto de movimiento, presenta buena opacificación de la arteria pulmonar y sus ramas. No se observan defectos de llene en el árbol arterial pulmonar compatibles con trombos. Dilatación del tronco de la arteria pulmonar mide 48 mm de diámetro. Cámaras cardiacas aumentadas de tamaño, con relación VD/VI mayor a uno. Resto de los grandes vasos mediastínicos sin alteraciones. Leve ateromatosis de aorta descendente. Árbol traqueo-bronquial principal permeable. Patrón en mosaico de profusión bilateral, de predominio en lóbulos superiores y medio, asociado a algunas opacidades nodulares centrolobuilillares en vidrio esmerilado y disminución brusca de calibre de las ramas de las arterias pulmonares posterior a la bifurcación de sus rarmas principales. No se observan linfonodos mediastínicos aumentados de tamaño. Superficies pleurales y pericardio sin alteraciones. Esqueleto torácico sin lesiones traumáticas ni infiltrativas evidentes.

Impresión:
Examen sin evidencias de tromboembolismo pulmonar. Signos de hipertensión pulmonar.